Hallazgos:
Examen técnicamente adecuado, con buena opacificación de la arteria pulmonar y sus ramas. No se observan defectos de llene en el árbol arterial pulmonar compatibles con trombos. Tronco de la arteria pulmonar de 22 mm de diámetro. Cámaras cardiacas de tamaño conservado, con relación VD/VI < 1. No se observa derrame pericárdico. La aorta ascendente mide 39 mm de diámetro. Ateromatosis calcificada aórtica y de vasos coronarios. No se observan linfonodos mediastínicos aumentados de tamaño. Superficies pleurales y pericardio sin alteraciones. Tráquea y bronquios principales permeables. No se observan focos de condensación ni nódulos sospechosos. Moderado enfisema centrolobulillar bilateral, de predominio en los lóbulos superiores. Opacidades lineales periféricas bilaterales, de aspecto inespecífico. Finas bandas atelectásicas bibasales. Severos cambios degenerativos de la columna dorsal, con fractura por aplastamiento del cuerpo vertebral T10 y compromisos de la plataforma superior de T12 e inferior de L1. Pequeña hernia hiatal por deslizamiento.

Impresión diagnóstica:
Examen sin evidencias de tromboembolismo pulmonar. Moderado enfisema pulmonar bilateral. Ateromatosis calcificada aórtica y de vasos coronarios. Atelectasias subsegmentarias bibasales. Severos cambios degenerativos de la columna dorsal, con fractura del cuerpo vertebral T10. Hernia hiatal por deslizamiento.